Hallazgos:
Se logra adecuado contraste a nivel de arteria pulmonar y ramas segmentarias. Extensos defectos de llene que compromete las arterias pulmonares principales derechas e izquierda y segmentarias bilaterales. Arteria pulmonar a nivel de la bifurcación de calibre normal, mide 27 mm. Cámaras cardiacas de tamaño normal, el tabique interventricular se observa recto, lo que podría traducir sobrecarga derecha. Árbol tráqueo-bronquial principal permeable. Grandes vasos mediastínicos de trayecto y calibre normal. Leve cantidad de derrame pleural bilateral. Atelectasia pasiva bibasal. No se observa linfonodos mediastínicos aumentados de tamaño.

Impresión:
Extenso tromboembolismo pulmonar bilateral.Posible sobrecarga ventricular derecha. Derrame pleural bilateral.